TOMOGRAFÍA COMPUTADA DE TÓRAX
DESCRIPCIÓN DE HALLAZGOS: Árbol traqueo-bronquial principal permeable. Importante disminución de volumen del pulmón izquierdo, asociado a ascenso diafragmático ipsilateral. Líneas y bandas radiopacas, en ambos lóbulos del pulmón izquierdo, de aspecto cicatricial - residual. No se observa condensación. Dos pequeños nódulos de 2 mm de diámetro, en el segmento apical de LSD (imagen 52) y en el segmento basal anterior del LID (imagen 101) Se evidencia pequeña imágen densa en superficie pleural izquierda (imagen 71). Resto de superficies pleurales y pericardio sin alteraciones. Corazón de tamaño normal. Desviación del mediastino hacia la izquierda. Grandes vasos mediastínicos de trayecto y calibre normales. No se observan linfonodos mediastínicos aumentados de tamaño. Aumento de grosor parietal del esófago proximal, asociado a aumento de la densidad del tejido adiposo adyacente al arco aórtico, sugerentes de cambios postactinicos. Esqueleto torácico sin lesiones traumáticas ni infiltrativas evidentes. Catéter de quimioterapia con reservorio en pared torácica derecha, con su extremo distal insinuado en tronco venoso braquiocefálico izquierdo. Cambios postquirúrgicos esternales. Material de sutura en el LSI.
IMPRESIÓN: Cambios pulmonares y mediastínicos izquierdos probablemente postactinicos. Pequeños nódulos pulmonares derechos de carácter inespecífico.